Hallazgos:
Tráquea y bronquios fuentes permeables. Grandes vasos mediastínicos de calibre y trayecto conservado. Pulmones bien insuflados. En segmento ápico-posterior del lóbulo superior izquierdo persiste masa de 5 x 2,8 x 3,6 cm aproximadamente, sin variaciones significativas con respecto a estudio previo. Los nódulos pulmonares observados en el lóbulo superior derecho y segmento ápico-posterior del lóbulo superior izquierdo no han presentado variaciones en su tamaño. No han aparecido nuevos nódulos pulmonares. En ambas bases pulmonares se observan imágenes en vidrio esmerilado asociado a bronquiolectasias y bronquiectasias por tracción en patrón reticular intralobulillar. No se observa derrame pleural ni neumotórax. Corazón de tamaño conservado. Catéter de quimioterapia en vena cava superior. En ventana ósea se observa lesión lítica del cuerpo vertebral de T6 y lesión blastica a nivel de la escápula derecha, sin variaciones significativas respecto a estudio previo.

Impresión diagnóstica:
Control de Ca de colon operado con implante pulmonar secundario, sin cambios significativos respecto a estudio previo. Nódulos pulmonares de aspecto indeterminado, estables en tamaño. Enfermedad pulmonar difusa con algunos elementos de fibrosis, sin cambios.